TC de tórax

Hallazgos:
Examen limitado por artefacto de movimiento. Adecuado contraste en arteria pulmonar y ramas principales. No se observa defectos de llene en arteria pulmonar ni ramas principales, la evlauacion de las ramas segmentarias algo limitada por artefacto de movimiento. Diámetro de arteria pulmonar en bifurcacion 2,4 cm. Corazón de aumentado de tamaño. No se observa derrame pericárdico. Relacion VD : VI menor a 1. Aorta toracica y vasos supraaorticos permeables, configuracion habitual. Elongacion de aorta toracica, con presencia de algunas placas ateromatosas calcicas parietales. Hipoinsuflacion pulmonar. Traquea y bronquios principales permables. No se observa derrame pleural, ni neumotórax. Condensación subsegmentaria basal posterior izquierda y en lóbulo medio, algo triangular, posiblemente con componente atelectásico asociado. Algunas bronquiectasias asociado a finas bandas densas en ápex derecho, de aspecto secuelar. Áreas de enfisema paraseptal periferico basal derecho. Espondilosis dorsal multisegmentaria con cambios de aspecto degeneratico.

Impresión:
Estudio sin evidencias de tromboembolismo pulmonar. Cardiomegalia. Ateromatosis calcica de aorta torácica. Foco de condensación basal izquierdo y en lóbulo medio, algo triangular de pequeño tamaño, posiblemente con componente atelectásico asociado. Cambios de aspecto cicatricial secuelar en ápex derecho.